INFORME DE TC DE TÓRAX
DESCRIPCIÓN DE HALLAZGOS: Árbol traqueo-bronquial principal permeable. No se observan imágenes de condensación ni nódulos sospechosos. Leve enfisema centrolobulillar. Atelectasia subsegmentaria basal medial anterior del lóbulo inferior izquierdo. Derrame pleural izquierdo, de leve cuantía, sin evidencia de engrosamiento y con densidad en rango líquido. Pericardio sin alteraciones. Corazón aumentado difusamente de tamaño. Prótesis valvular mitral. Cambios postquirúrgicos de revascularización miocárdica. Marcapasos bicameral en la región pectoral izquierda, con electrodos continuos, con extremos en aurícula y ventrículo derecho. Grandes vasos mediastínicos de trayecto y calibre normales. Ateromatosis aórtica con placas hipodensas y calcificadas. No se observan linfonodos mediastínicos aumentados de tamaño. Estructura ósea sin lesiones destructivas o infiltrativas. Suturas metálicas esternales. Nódulos tiroideos bilaterales menores de 10 mm. Esqueleto torácico sin lesiones traumáticas ni infiltrativas evidentes.
IMPRESIÓN DIAGNÓSTICA: Derrame pleural izquierdo de leve cuantía. Cardiomegalia. Ateromatosis aórtica.